TC de tórax

Descripción de hallazgos:
Árbol tráqueo-bronquial principal permeable. Pulmones poco insuflados. Opacidades multifocales en vidrio esmerilado asociadas a patrón reticular fino, parchadas de predominio central, confluentes, que comprometen todos los lóbulos. No se identifica nódulos pulmonares mayores de 4 mm. No se observa derrame pleural. Corazón de tamaño normal. Calcificaciones en arterias coronarias. Grandes vasos mediastínicos de trayecto y calibre normal. Placas de ateroma en aorta y troncos arteriales supraaórticos. Linfonodos subcarinal e hiliar derecho aumentados de tamaño, mide 11 y 9 mm en el eje menor repsectivamente. Linfonodos subcarinales e hiliares calcificados.

Impresión diagnóstica:
Opacidades pulmonares parchadas multifocales, de origen posiblemente inflamatorio-infeccioso. Ateromatosis aortocoronaria y de troncos arteriales supraaórticos. Adenopatías subcarinales e hiliares derechas inespecíficas.